Hallazgos: Tráquea y bronquios fuentes principales permeables. Numerosos nódulos pulmonares sólidos de distintos tamaños, los mayores de hasta 10 mm. No se observa derrame pleural. Tamaño cardíaco normal. Grandes vasos mediastínicos de calibre normal. Linfonodos mediastinicos, todos menores de 10 mm en el eje menor. Numerosas fracturas costales bilaterales con callo óseo en formación. Aplastamiento de la plataforma superior de la vertebra D11. Nódulo hipodenso de 18 mm en el segmento III del hígado, compatible con quiste simple.
Impresión diagnóstica: Múltiples nódulos sólidos pulmonares compatibles con metástasis. Fracturas costales bilaterales y aplastamiento de la plataforma vertebral superior D11. /addendum 3/27/2014 Addendum done by: JAR Addendum: Imagen focal hepática hipodensa en el segmento III, de 18 mm, con algunos tabiques, la que puede corresponder a una lesión quística compleja, dado los antecedentes clínicos se sugiere complementar con una TC de Abdomen y Pelvis con contraste